ANTECEDENTES: Disnea.
HALLAZGOS: Vía aérea permeable y de calibre conservado. Parénquima sin focos de condensación. Pequeño nódulo de 5 mm en la língula con un tenue halo de vidrio esmerilado (imagen 142). No se observa derrame pleural. Aorta de trayecto y calibre conservado. Arteria pulmonar de calibre normal. Corazón normal. Linfonodos hiliares y mediastínicos de tamaño normal. Esófago de grosor conservado. Estructura ósea sin lesiones.
IMPRESIÓN DIAGNÓSTICA: Pequeño nódulo pulmonar izquierdo inespecífico, que podría ser de origen inflamatorio.